Tomografía computada de tórax

Hallazgos:
Origen común del tronco arterial braquiocefálico y de la arteria carótida común izquierda, como variante de la normalidad. Dilatación aneurismática de aorta torácica en relación a los cuerpos vertebrales T8 -T10, con una úlcera penetrante parcialmente trombosada que mide 16 mm de profundidad y 65 mm de diámetro céfalo-caudal, sin variación significativa respecto estudio previo. Restantes segmentos de la aorta torácica de calibre conservados en todos sus segmentos. Extensa ateromatosis aortocoronaria y de vasos supraaórticos sin variación. Medidas de la aorta: Segmento Medida (mm) Anillo valvular aórtico 26 Porción sinusal 36 Unión sino-tubular 29 Aorta ascendente proximal 33 Aorta ascendente distal 30 Arco aórtico transverso 29 Arco aórtico distal 29 Istmo 29 Aorta descendente 27 Tronco de la arteria pulmonar de 29 mm de diámetro. Corazón aumentado de tamaño normal. No se observa derrame pericárdico. Calcificación en el plano valvular mitral y aórtico sin variación. Linfonodos paratraqueales inferiores derechos y subcarinales de hasta 9 mm de diámetro menor, de menor tamaño que en estudio previo. Árbol traqueo-bronquial principal permeable. Persisten sin variación significativa la masa y nódulos sólidos, periféricos, con calcificaciones en su espesor y determinan retracción de las cisuras adyacentes, las que se ubican en el lóbulo medio, segmento basal anterior del LID y lígula y miden 36, 26 y 25 mm respectivamente. Ya no se observa derrame pleural. Fracturas costales de la novena y décima costilla a izquierda y de la octava y novena costilla a derecha conocidas. Severos cambios degenerativos de la columna dorsal, con posible anquilosis de los cuerpos vertebrales de T9-T10.

Impresión diagnóstica:
Dilatación aneurismática de la aorta torácica asociado a ulcera penetrante, con flap de disección n en la aorta descendente con lumen falso permeble yin variación significativa. Estabilidad en la masa y nódulos pulmonares bilaterales, considerar posible origen neoplásico. Resolución del derrame pleural izquierdo loculado. Cardiomegalia. Calcificaciones del plano valvular aórtico y mitral. Severa ateromatosis aortocoronaria y de vasos supraaórticos. Secuelas de fracturas costales bilaterales.